Hallazgos: Examen con artefacto por movimiento respiratorio e hipoinsuflación, buena opacificación de la arteria pulmonar y sus ramas. No se identifica defectos de llenado sugerentes de trombos. Tronco de la arteria pulmonar de 27 mm de diámetro. Corazón de tamaño normal, con relación VD/VI < 1. No se observa linfonodos mediastínicos aumentados de tamaño. Tráquea y bronquios principales permeables. Atelectasias bibasales. No se observa focos de condensación ni nódulos. No se identifica derrame pleural ni neumotórax. Esqueleto torácico sin lesiones agresivas
Impresión diagnóstica: Examen sin evidencias de tromboembolismo pulmonar. Atelectasias bibasales.